TC de tórax
Hallazgos: Árbol tráqueo-bronquial principal permeable. Grandes vasos mediastínicos de trayecto y calibre normal. Corazón de tamaño normal. Calcificaciones valvulares aórticas. Ateromatosis calcica coronaria. Ascenso de la cúpula frénica izquierda, asociado a atelectasias subsegmentarias en la base pulmonar izquierda. Derrame pleural laminar a izquierda. No se observa linfonodos mediastínicos aumentados de tamaño. Incidentalmente en cortes abdominales se observa aumento de la atenuación del tejido adiposo peri renal izquierdo, hallazgo inespecifico, que pudiese estar en el contexto de un cuadro inflamatorio u obstructivo.